Informe de TC de tórax
Hallazgos: Examen limitado por artefacto de movimiento. Tubo endotraqueal con extremo distal de 22 mm sobre la carina. Árbol traqueo bronquial principal permeable. Extenso foco de condensación que compromete todos los segmentos de lóbulos superior e inferior izquierdos. En el pulmón derecho se observa focos de condensación - atelectasia en los segmentos basales del lóbulo inferior derecho, pequeños focos de condensación y nódulos centrolobulillares en el segmento posterior del lóbulo superior derecho y lóbulo medio. No se identifica derrame pleural Grandes vasos mediastínicos de calibre normal. En tronco de la arteria pulmonar mide 29 mm. Corazón de tamaño normal. No se identifica líquido pericárdico. Adenopatías en grupos subaórtico, paratraqueal derecho inferior e hiliar derecho. Lesión nodular de 6 mm en el músculo pectoral mayor izquierdo, de densidad grasa, compatible con lipoma. No se observan lesiones óseas de aspecto agresivo. Catéter yugular derecho con extremo en vena braquiocefálica derecha.
Impresión: Hallazgos compatibles con neumonía multifocal. Adenopatías mediastínicas.